INFORME DE TC DE TÓRAX

DESCRIPCIÓN DE HALLAZGOS:
Arbol tráqueo bronquial principal permeable. Parénquima pulmonar sin imágenes de condensación ni nódulos. Pequeña opacidad en banda basal izquierda de aspecto cicatricial. No se observan linfonodos mediastínicos aumentados de tamaño. Corazón de tamaño normal. Pericardio sin alteraciones. Grandes vasos mediastínicos de trayecto y calibre normales, permeables. No se observa derrame pleural. Esqueleto torácico sin lesiones destructivas. Catéter de reservorio de quimioterapia con extremo distal insinuado en vena cava superior.

IMPRESIÓN DIAGNÓSTICA:
Examen sin evidencias de diseminación torácica de primario conocido.